Informe de TC de tórax
Hallazgos: Examen técnicamente adecuado, con buena opacificación de la arteria pulmonar y sus ramas. No se observa defectos de llene en el árbol arterial pulmonar compatibles con trombos. El tronco de la arteria pulmonar mide de 20 mm. Cámaras cardíacas de tamaño conservado, con relación VD/VI menor a 1. No se observa derrame pericárdico. Restantes vasos mediastínicos sin alteraciones. No se observa linfonodos mediastínicos aumentados de tamaño. Leve derrame pleural bilateral, mayor a derecha. Ascenso del hemidiafragma derecho. Focos de relleno alveolar que comprometen el lóbulo superior derecho y los lóbulos inferiores. Escaso enfisema paraseptal en los lóbulos superiores. Catéter venoso subclavio derecho con extremo distal en vena cava superior. Esqueleto torácico sin lesiones traumáticas ni destructivas. Severa cantidad de líquido libre abdominal.
Impresión: Examen sin evidencia de tromboembolismo pulmonar. Focos de condensación compatibles con neumonía multifocal. Leve derrame pleural bilateral, mayor la derecha. Ascitis severa.